DESCRIPCIÓN DE HALLAZGOS:
Árbol traqueo-bronquial principal permeable. Pulmones sin imágenes de condensación ni nódulos sospechosos. Linfonodo cisural izquierdo de 5 mm. Mínimo enfisema pulmonar centrolobulillar de predominio el lóbulos superiores. Superficies pleurales y pericardio sin alteraciones. Corazón de tamaño normal. Grandes vasos mediastínicos de calibre y trayecto normales. Aorta con pequeñas placas calcificadas. No se observan linfonodos mediastínicos mayores de 10 mm. Esqueleto torácico sin lesiones traumáticas ni infiltrativas. Leve espondilosis dorsal multisegmentaria.

IMPRESIÓN:
Examen sin hallazgos sugerentes de diseminación torácica. Mínimo enfisema pulmonar. Ateromatosis cálcica de la aorta.